Tomografía computada de tórax
Descripción de hallazgos: Árbol traqueo-bronquial principal permeable. No se observan imágenes de condensación ni nódulos. Atelectasia subsegmentaria en lóbulo inferior izquierdo. Superficies pleurales lisas. No hay derrame pleural. Corazón de tamaño normal. No se observan linfonodos mediastínicos aumentados de tamaño. Esqueleto torácico sin lesiones destructivas, cambios degenerativos de articulación manubrio esternal. Esteatosis hepática.
Impresión: Esteatosis hepática. Cambios degenerativos de articulación manubrio esternal.